HALLAZGOS:
Al igual que en los estudios previos se observa un nódulo pulmonar no calcificado ubicado en el segmento basal lateral del lóbulo inferior derecho, que mide 6 mm de diámetro mayor, y no ha variado significativamente respecto a los estudios precedentes. No se observan nuevos nódulos pulmonares. Tráquea y bronquios principales permeables. En el mediastino no se observa adenopatías. La aorta y la arteria pulmonar son de calibre normal. Corazón de tamaño normal. No hay alteraciones pericárdicas. Esófago torácico de características normales.

IMPRESIÓN:
Nódulos pulmonares del lóbulo inferior derecho, estable. Se sugiere realizar control con tomografía computada no contrastada en un año.